INFORME DE TC DE TÓRAX

HALLAZGOS:
Traqueostomía con extremo distal a 65 mm de la carina. El cuff impresiona alguno sobredistendido. Árbol traqueo-bronquial principal permeable, con escasas secreciones en interior de la tráquea. Atelectasias subsegmentarias bibasales. Pulmones sin imágenes de condensación ni nódulos sospechosos. Superficies pleurales y pericardio sin alteraciones. Corazón de tamaño normal. Grandes vasos mediastínicos de trayecto y calibre normales. No se observan linfonodos mediastínicos aumentados de tamaño. Esqueleto torácico sin lesiones traumáticas ni infiltrativas evidentes. Catéter yugular izquierdo con extremo distal en vena cava superior. Gastrostomía con balón intragástrico.

IMPRESIÓN:
Examen sin hallazgos significativos.